Informe de TC de tórax

Hallazgos:
Árbol tráqueo-bronquial principal permeable con algunas secreciones en su lumen. Pulmones hipoinsuflados, con focos de relleno alveolar bibasales mayor a izquierda. Bula apical derecha aislada de 15 mm No se observa derrame pleural. No se observan linfonodos mediastínicos aumentados de tamaño. Grandes vasos mediastínicos de trayecto y calibre normal. Corazón de tamaño normal.

Impresión:
Condensaciones pulmonares bibasales. Bula apical derecha.